TC DE TÓRAX

DESCRIPCIÓN DE HALLAZGOS:
Control cáncer testicular operado. Última tomografía para comparar de noviembre de 2018. Hallazgos. Vía aérea principal permeable. Leve engrosamiento difuso de las paredes bronquiales. No se identifica focos de condensación ni nódulos pulmonares sospechosos. Nódulo calcificado en el segmento anterior de lóbulo superior derecho, benigno. No se observa derrame pleural. Grandes vasos mediastínicos permeables y de calibre normal. Corazón de tamaño normal, no se observa derrame pericárdico, tampoco se observaron adenopatías. Sin lesiones óseas de carácter destructivo.

IMPRESIÓN:
Sin evidencia de diseminación secundaria.